Hallazgos:
Árbol tráqueo-bronquial principal permeable. Grandes vasos mediastínicos de trayecto y calibre normal. Pulmones bien insuflados, sin sombras de condensación. Nódulo de 4mm subpleural y de 3mm en segmento lateral de lóbulo medio. Nódulo de 3mm en segmento lingular superior. No se observa derrame pleural. No se observa linfonodos mediastínicos aumentados de tamaño. Corazón de tamaño normal.

Impresión diagnóstica:
No hay signos de fibrosis pulmonar. Pequeños nódulos pulmonares de naturaleza indeterminada.